Tomografía computada de tórax

Hallazgos:
Árbol traqueo-bronquial principal permeable. Pulmones parcialmente insuflados. Opacidades en vidrio esmerilado en ambos campos pulmonares de predominio en lóbulo superior derecho y segmento superior del inferior izquierdo, asociado a engrosamiento peribronquial. Bandas atelectasias seculares en lóbulo inferior derecho. Leve derrame pleural bilateral mayor a derecha. Leve derrame pericárdico. Corazón de tamaño normal. Grandes vasos mediastínicos de trayecto y calibre normales. leve ateromatosis calcificada del arco aórtico. Adenopatías mediastínicas bilaterales, la mayor subcarinal mide hasta 17 mm. Esqueleto torácico sin lesiones. Incidentalmente se observan múltiples adenopatías retroperitoneales.

Impresión diagnóstica:
Opacidades en vidrio esmerilado y engrosamiento peribronquial de aspecto inflamatorio - infeccioso. Adenopatías mediastínicas y retroperitoneales. Leve derrame pleural bilateral mayor a derecha. Bandas seculares en lóbulo inferior derecho. Leve derrame pericárdico.